Descripción de hallazgos:
Examen técnicamente adecuado, con buena opacificación de la arteria pulmonar y sus ramas. No se observan defectos de llene en el árbol arterial pulmonar compatibles con trombos. Tronco de la arteria pulmonar de 26 mm de diámetro, normal. Cámaras cardiacas de tamaño conservado, con relación VD/VI < 1. Calcificaciones en el anillo mitral. Aorta de calibre normal, con placas parietales parcialmente calcificadas. Linfonodos paratraqueales inferiores de hasta 10 mm, subcarinales de 12 mm, hiliares derechos de 14 mm, retrocrurales de 6 mm. Leve derrame pleural bilateral. Árbol traqueo-bronquial principal permeable. Secreciones traqueales. Tubo de traqueostomía bien situado. Atelectasia completa del LII y parcial del LID. Opacidades parchadas en vidio esmerilado bilaterales, y pequeños focos de relleno alveolar parchados bilaterales, de predominio peribroncovascular en el LID, de aspecto inflamatorio-infeccioso. Opacidad irregular de 17 mm en la língula, posiblemente del mismo origen. Esqueleto torácico sin lesiones traumáticas ni infiltrativas evidentes. Tubo pleural derecho en 6° espacio intercostal, con extremo en relación al segmento apical del LID, com trayecto cisural. Vías venosas yugular y subclavia derechas, con extremos en vena cava superior. Sonda enteral con extremo en cámara gástrica.

Impresión diagnóstica:
Examen sin evidencias de tromboembolismo pulmonar. Las opacidades en vidrio esmerilado, opacidad irregular de la língula y pequeños focos de relleno alveolar parchados bilaterales, impresionan de origen inflamatorio-infeccioso. Leve derrame pleural bilateral. Atelectasia completa del LII y parcial del LID. Adenopatías mediastínicas e hiliares, inespecíficas. Ateromatosis aortica. Calcificaciones en el anillo mitral.